Tomografía computada de tórax
Descripción de hallazgos: Vía aérea principal permeable. No se observa focos de condensación ni nódulos pulmonares mayores de 4 mm. No se observa derrame pleural. Superficies pleurales lisas. Grandes vasos mediastínicos permeables y de calibre normal. Reservorio subcutáneo pectoral derecho con catéter con extremo distal insinuado en aurícula derecha. Corazón de tamaño normal. No se observa derrame pericárdico. Linfonodos mediastínicos de tamaño normal. No se observa adenopatías hiliares ni axilares. Esqueleto torácico sin lesiones destructivas.
Impresión: Sin evidencias de diseminación de enfermedad de base.